Tomografía computada de tórax
Descripción de hallazgos: El árbol traqueobronquial es de calibre normal y permeable, pero con abundantes secreciones a nivel traqueal hasta la carina. No se identifican linfonodos mediastínicos aumentados de tamaño. Aorta torácica de calibre normal, permeable con placas de ateroma blandas y calcificadas especialmente en su segmento descendente. Arteria pulmonar de calibre normal, presenta una adecuada opacificación de sus ramas principales. Catéter venoso central ingresando por vena subclavia derecha con extremo insinuado en aurícula derecha. Corazón de tamaño normal. Esófago torácico ocupado en su lumen por una sonda enteral cuyo extremo se ubica a nivel del antro píloro. Campos pulmonares hipoinsuflados, presentan condensaciones de aspecto atelectásico bibasales asociado a derrame pleural de mayor cuantía a derecha. No se observan signos de neumotórax.
Impresión diagnóstica: Codensaciones atelectásicas bibasales asociado a derrame pleural, mayor a derecha. Ateromatosis aórtica.